TC DE TÓRAX

HALLAZGOS:
Tráquea y bronquios principales permeables. Persiste signos de linfangitis carcinomatosa evidente en los lóbulos superiores y lóbulo inferior derecho, de similar a extensión con respecto a estudio previo. Múltiples nódulos pulmonares bilaterales de distribución aleatoria, los cuales no han variado significativamente de tamaño. El de mayor tamaño en el lóbulo inferior derecho mide 27 mm (imagen 250) No se observa derrame pleural ni pericárdico. Corazón de tamaño normal. Calcificación de arterias coronarias. Grandes vasos mediastínicos de trayecto y calibre normales. Ateromatosis cálcica de la raíz aórtica y arco aórtico. Reservorio de quimioterapia la región pectoral derecha con extremo distal en vena cava superior. Persisten adenopatías mediastínicas bilaterales, paratraqueal inferior derecha de 12 mm y paraaórtica de 22 mm (antes 17 mm). Adenopatías hiliares bilaterales de hasta 15 mm (antes 13 mm). Adenopatía adyacente a cadena mamaria interna derecha de 15 mm, sin cambios. Persiste lesiones escleróticas en esqueleto torácico axial, esternón y arcos costales bilaterales.

IMPRESIÓN:
Metástasis pulmonares sin cambios significativos respecto a estudio previo. Signos de linfangitis carcinomatosa, de similar extensión. Adenopatías mediastínicas e hiliares bilaterales de leve mayor tamaño. Lesiones esqueléticas secundarias sin cambios.